Informe de TC de tórax
Hallazgos: Vía aérea principal permeable. Áreas parcheadas difusas de vidrio esmerilado de distribución periférica y morfología redondeada Pequeño foco de condensación periférica en la periferia del segmento apical del LID. Atelectasias subsegmentaria en ambos lóbulos inferiores. No se identifican nódulos sospechosos. No se observa derrame pleural ni pericárdico. Corazón de tamaño normal. Grandes vasos mediastínicos de trayecto y calibre normales. Escasa ateromatosis aórtica. No se observan linfonodos mediastínicos aumentados de tamaño. Esqueleto torácico sin lesiones de aspecto destructivo.
Impresión: Hallazgos considerados típicos de neumonía COVID-19.